TC de tórax
Hallazgos: Árbol traqueo-bronquial principal permeable. No se observa focos de condensación. Resolución de las opacidades de aspecto nodular visibles en examen previo. No han aparecido nuevos nódulos sospechosos. Discreto aumento de las opacidades reticulares bibasal subpleural con algunas bronquiolectasias de predominio en lóbulos inferiores. No se observa derrame pleural. Corazón de tamaño normal. Superficie pericárdica sin alteraciones. No se observan adenopatías mediastínicas. Cambio degenerativos dorsales. No se observan lesiones óseas destructivas en el esqueleto torácico. Algunos nódulos tiroideos de hasta 3 mm. Pequeña imagen nodular esplénica hipodensa de 3 mm, sin cambios.
Impresión diagnóstica: Resolución de las opacidades nodulares visualizadas en examen previo. Leve opacidad reticular subpleural bilateral de leve mayor cuantía que en examen previo.